Descripción de hallazgos:
Árbol traqueo bronquial principal permeable. Leve engrosamiento de las paredes bronquiales. Pulmones adecuadamente insuflados. No se observan imágenes de condensación. No se observan nódulos mayores de 4 mm. En particular en el segmento superior del lóbulo inferior derecho no se observa nódulo. Moderado enfisema pulmonar de predominio paraseptal y en lóbulos superiores, con bulas apicales de hasta 44 mm, sin cambios. Superficies pleurales y pericárdicas sin alteraciones. Corazón de tamaño normal. Grandes vasos mediastínicos de calibre y trayecto normales. Ateromatosis aortica y de vasos supraaórticos calcificada. No se observan linfonodos mediastínicos mayores de 10 mm de diámetro menor. Reservorio de quimioterapia en la pared antero-superior izquierda, con extremo distal en vena cava superior. Lesión esclerótica en columna dorsal, costillas bilaterales. Se estudia escápula izquierda, sin cambios respecto a examen previo. Aplastamiento del cuerpo vertebral de T2 y T9, sin cambios.

Impresión diagnóstica:
Moderado enfisema pulmonar. Lesiones escleróticas en columna dorsal, costales y cintura escapular, sin cambios. Ateromatosis cálcica aórtica y de vasos supra-aórticos.